Informe de TC de tórax
Hallazgos: Adecuado contraste de arteria pulmonar y sus ramas. Defectos de llene hipodensos centrales en arteria pulmonar derecha, previo a la bifurcación, con extensión a ramas lobares y segmentarias. El tronco arteria pulmonar es de calibre normal. Corazón de tamaño conservado, con adecuada relación entre sus cámaras. Aorta torácica de calibre normal, con extensas placas ateromatosas de predominio hipodenso, de superficie ulcerada en el arco y la aorta descendente, estas placas se extienden a los orígenes de los troncos supraaórticos, comprometiendo al menos el 50% de origen de la AC común izquierda. Linfonodo paracardíaco izquierdo de 9 mm. Hernia hiatal por deslizamiento, con fondo gástrico ascendido al tórax. No se observa derrame pleural. Vía aérea principal permeable. No se observa focos de condensación. Atelectasias subsegmentarias en língula, lóbulo medio y lóbulos inferiores. Moderado enfisema pulmonar de predominio paraseptal, con bulas en los lóbulos superiores. No se identifica nódulos pulmonares sospechosos. Fracturas costales cabalgadas de tercero, cuarto y quinto arcos costales anteriores derechos. Acuñamiento de cuerpo vertebral T12.
Impresión diagnóstica: Tromboembolismo pulmonar central derecho sin signos de sobrecarga ventricular derecha. Ateromatosis aórtica y de troncos supraaórticos, con placas de aspecto vulnerable, según lo descrito. Adenopatía paracardíaca izquierda, inespecífica. Enfisema pulmonar moderado. Fracturas costales derechas y acuñamiento vertebral. Hernia hiatal.